Antecedentes clínicos de baja de peso en estudio. Hallazgos. Tráquea y bronquios de calibre normal, permeables. Pequeño divertículo traqueal. No se identifica lesiones nodulares pulmonares ni áreas de condensación. Banda atelectásica residual en el segmento basal anterior del lóbulo inferior derecho. No hay evidencias de derrame pleural. Corazón de tamaño normal. Arteria pulmonar y aorta de calibre conservado. No se identifica adenopatías en el mediastino. Nódulo hipodenso tiroideo derecho que mide 7 mm. No se identifica lesiones óseas destructivas. Leve deformidad la aorta descendente retrocrural, con prominencia de pilares diafragmáticos, sin determinar estenosis. Origen precoz de la arteria gástrica izquierda.
Impresión: Pequeño nódulo tiroideo derecho.